Tomografía computada de tórax

Hallazgos:
Artefacto de movimiento, lo que degrada la calidad de la imagen. Adecuado contraste de arteria pulmonar y ramas principales. No se observa defectos de llene sugerentes de trombos. Tronco de la arteria pulmonar de calibre normal, mide 24 mm. Corazón globalmente aumentado de tamaño, con una relación ventrículo derecho-ventrículo izquierdo menor a 1. Aorta permeable y de calibre conservado, con placas de ateroma parietales parcialmente calcificadas. No se observa linfonodos mediastínicos mayores de 10 mm. Pulmones hipoinsuflados, pequeños focos peribronquiales de condensación en LSD. Imagen lineal densa en el vértice del pulmón izquierdo de aspecto residual. No se observa derrame pleural. Vía aérea principal permeable, con algunas secreciones del lumen de tráquea y bronquios principales. Tubo endotraqueal con extremo a 32 mm de la carina. Sonda enteral con extremo en fondo gástrico.

Impresión:
Examen sin evidencias de tromboembolismo pulmonar. Cardiomegalia. Ateromatosis cálcica aórtica.